Informe de TC de tórax
Hallazgos: Se logra adecuada opacificación de la arteria pulmonar y sus ramas, identificando en las ramas segmentarias basales derechas defectos de llene compatible con tromboembolismo pulmonar. El tronco de la arteria pulmonar mide 32 mm. Corazón de tamaño normal. Leve derrame pericárdico. La relación ventrículo derecho-ventrículo izquierdo es menor a uno. Aorta es de calibre y trayecto normal. Calcificaciones parietales aórticas, válvula aórtica y arterias coronarias Árbol traqueobronquial permeable. Tubo endotraqueal a 1,5 cm de la carina. Derrame pleural bilateral, moderado a derecha y leve a izquierda, asociado a focos de condensación-atelectasicas bibasales. No se identifican linfonodos mediastínicos aumentados de tamaño. Vía venosa central subclavia derecha con extremo distal en vena cava superior. Cateter Swanz- Ganz bien posicionado. El extremo distal se ubica en la arteria pulmonar derecha. Sonda enteral con extremo distal en estómago que se encuentra ascendido en tórax por gran hernia hiatal por deslizamiento.
Impresión: Tromboembolismo pulmonar agudo segmentario basal derecho. Derrame pleural bilateral, moderado a derecha y leve a izquierda, asociado a focos de condensación-atelectasias bibasales. Gran hernia hiatal por deslizamiento. Ateromatosis cálcica aórtica y coronaria.